Informe de TC de tórax
Hallazgos: Se logra adecuado contraste a nivel de arteria pulmonar y ramas segmentarias. Defecto de llene compatible con trombo a nivel de la arteria interlobar derecha que se extiende hacia la arteria del lóbulo medio, produciendo obstrucción completa de este vaso, así como a las ramas segmentarias del lóbulo inferior derecho (segmento superior, basal lateral y basal posterior). A izquierda se observan trombos en las ramas del segmento anterior del lóbulo superior, del segmento basal anteromedial y basal lateral del lóbulo inferior. Arteria pulmonar a nivel de la bifurcación de calibre normal, mide 22mm. Cámaras cardiacas de tamaño normal, sin desviación de septo y con relación VD/VI menor a 1. Leve enfisema paraseptal. Bandas atelectásicas y pequeños focos de condensación periférica en el lóbulo medio. Nódulo de 4mm en el lóbulo medio. Árbol tráqueo-bronquial principal permeable. Grandes vasos mediastínicos de trayecto y calibre normal. Ateromatosis cálcica del arco aórtico. No se observa derrame pleural. No se observa linfonodos mediastínicos aumentados de tamaño.
Impresión: Tromboembolismo pulmonar bilateral con compromiso de la arteria interlobar derecha y sus ramas, así como de ramas segmentarias a izquierda. No se observan signos de hipertensión pulmonar ni sobrecarga del ventrículo derecho. Condensación periférica y bandas atelectásicas del lóbulo medio que pudiesen estar en el contexto de TEP. Nódulo de naturaleza indeterminada en el lóbulo medio. Leve enfisema paraseptal. Ateromatosis cálcica del arco aórtico